Hallazgos: Árbol traqueo-bronquial principal permeable. Pulmones sin imágenes de condensación ni nódulos sospechosos. Finas atelectasias bibasales, en segmento anterior de lóbulo superior derecho y en lóbulo medio. Imágenes cistoídeas enfisematosas aisladas. Superficies pleurales y pericardio sin alteraciones. Aurícula izquierda aumentada tamaño. El resto de las cavidades cardíacas impresiona de tamaño conservado. Algunas calcificaciones en el plano del anillo mitral. Grandes vasos mediastínicos de trayecto normal. Aorta torácica ascendente de tamaño límite normal alto, mide 40 mm, con leve ateromatosis cálcica aórtica y de algunos vasos supraaórticos. No se observan linfonodos mediastínicos aumentados de tamaño. Esqueleto torácico sin lesiones traumáticas ni destructivas. Cambios degenerativos de columna dorsal.
Impresión: Examen sin evidencia de diseminación torácica de primario conocido. Crecimiento auricular izquierdo. Leve ateromatosis aórtica y de vasos supraaórticos.